Informe de TC de tórax
Descripción de hallazgos: Vía aérea principal permeable. No se observa focos de condensación. Nódulo de 3 mm en segmento basal medial del lóbulo inferior derecho (imagen 144). Nódulo de 4 mm en segmento basal posterior del lóbulo inferior izquierdo (imagen 142). No se observa derrame pleural ni neumotorax. Grandes vasos mediastínicos de calibre normal. Placas de ateromas parcialmente calcificadas parietales aórticas con placa hipodensa de superficie levemente irregular a nivel el arco. Defectos de llene parciales en ramas para los segmentos basales anterior y posterior del lóbulo inferior derecho, sugerentes de trombos. Corazón de tamaño normal. Linfonodos mediastinicos de tamaño normal. Hernia hiatal por deslizamiento. Imágenes escleróticas en séptimo arco costal posterior derecho, cuarto arco anterior izquierdo y en algunos cuerpos vertebrales dorsales inferiores.
Impresión diagnóstica: Hallazgos compatibles con tromboembolismo pulmonar segmentario y subsegmentario derecho, sin signos de sobrecarga ventricular derecha. Pequeños nódulos pulmonares bilaterales de naturaleza indeterminada. Ateromatosis cálcica aórtica. Imágenes escleróticas costales bilaterales y vertebrales. Pequeña hernia hiatal por deslizamiento.